TC de tórax

Descripción de hallazgos:
Vía aérea principal permeable. No se observa focos de condensación. Moderado enfisema paraseptal y centroacinar bilateral. No se observa nódulos pulmonares mayores de 3 mm. Banda parenquimatosa densa en segmento basal lateral del lóbulo inferior izquierdo de aspecto residual. No se observa derrame pleural. Grandes vasos mediastínicos de calibre y trayecto conservados, con extensas placas de ateroma mixtas parietales así como en troncos supraaórticos, especialmente con compromiso de la aorta descendente. Corazón de tamaño aumentado, con dilatación del VI y adelgazamiento de la pared lateral en el tercio inferior, asociado a una pequeña dilatación sacular. Calcificaciones en arterias coronarias. Linfonodos mediastínicos de tamaño normal, algunos calcificados. Pequeña hernia hiatal por deslizamiento. Pequeñas hernias diafragmáticas posteriores con contenido adiposo.

Impresión diagnóstica:
Moderado enfisema pulmonar. Ateromatosis cálcica aortocoronaria y de troncos supraaórticos, con placas de aspecto vulnerable en aorta descendente. Cardiomegalia, con dilatación leve del VI y pequeño aneurisma de la pared lateral, posiblemente secuelar isquémico.